Tomografía computada de tórax
Hallazgos: Árbol tráqueo bronquial principal permeable. Bronquiectasias cilíndricas aisladas en lóbulo medio, língula y segmento basal posterior del lóbulo inferior izquierdo. No se observan focos de condensación. El nódulo subsolido descrito en examen previo en el lóbulo superior derecho de 3 mm. no presenta cambios significativos. No se observan nódulos pulmonares mayores a 4 mm. Superficies pleurales y pericardio sin alteraciones. Corazón de tamaño normal. Grandes vasos mediastínicos de calibre y trayecto habituales. Aorta con calcificaciones parietales. No se observan linfonodos hiliares ni mediastínicos mayores a 10 mm. Esqueleto torácico sin lesiones destructivas.
Impresión: Sin cambios significativos.